HALLAZGOS: Persiste sin cambios la estenosis subglótica de la traquea y el engrosamiento parietal de ambos bronquios fuentes, y bronquios lobares, con oclusión subcompleta de bronquio fuente izquierdo y completa del bronquio del lóbulo medio con atelectasia secundaria de este lobulo. Algunas bandas atelectasicas en lobulo superior derecho y língula. Ya no son visibles las densidades centrolobulillares en "árbol en brote" del examen previo. No se observa nódulos ni derrame pleural. Grandes vasos mediastínicos de trayecto y calibre normal. No se observa linfonodos mediastínicos aumentados de tamaño. Corazón de tamaño normal. Lipomatosis mediastínica. Fracturas costales antiguas a izquierda consolidadas. Leve derrame pericárdico.
IMPRESIÓN DIAGNÓSTICA: Lesiones estenóticas de la vía aérea sin cambios significativos con respecto a examen previo. No se identifica nuevo compromiso pulmonar de su patología de base.